TC de tórax

Hallazgos:
Árbol traqueo-bronquial principal permeable. Mucosidades en el bronquio principal derecho. No se observa imágenes de condensación ni nódulos sospechosos. Algunas calcificaciones pleurales derechas de hasta 8 mm, inespecíficas. No se observa derrame pleural. Pericardio sin alteraciones. Corazón aumentado de tamaño, con dilatación de ambos ventrículos, en el ventrículo izquierdo destaca dilatación apical, con una imagen lineal hipodensa subendocardica anterolateral. Calcificaciones coronarias. El tronco de la arteria pulmonar se observa aumentado de calibre, mide 31 mm de diámetro. Resto de los grandes vasos mediastínicos de trayecto y calibre normales. Placas de ateroma de predominio hipodenso en la aorta. Conglomerado de adenopatías axilares derechas de hasta 30 mm. Esqueleto torácico sin lesiones traumáticas ni infiltrativas evidentes. Lóbulo tiroideo derecho aumentado de tamaño, la glándula presenta densidad heterogénea. Pequeña hernia hiatal por deslizamiento.

Impresión:
Adenopatías axilares derechas. Dilatación de la arteria pulmonar. Cardiomegalia y cambios de aspecto secuelar isquémico en VI. Bocio. Ateromatosis aortocoronaria.